INFORME DE TC DE TÓRAX
DESCRIPCIÓN DE HALLAZGOS: La colección del plano pleural derecho ha disminuido de tamaño y ya no presenta gas en su interior, el espesor es de aproximadamente unos 13 mm. Persiste una colección periaórtica derecha hipodensa, sin variación significativa. No se han agregado nuevas colecciones pleurales ni periaórticas. Derrame pericárdico laminar sin variación. Tráquea y bronquios principales permeables, del calibre normal y sin lesiones endoluminales. Gruesas bandas parenquimatosas pulmonares bibasales mayor a derecha de aspecto atelectásicas. Endoprótesis aórtica sin variación. No observo neumotórax ni neumomediastino. Gruesas calcificaciones del tramo de la válvula aórtica sin variación.
IMPRESIÓN DIAGNÓSTICA: Control de evolución, resolución del componente aéreo de la colección pleural y disminución de tamaño de la misma. Hematoma periaórtico sin signos de sangrado reciente. Bandas atelectásicas bibasales sin variación. Derrame pericárdico, laminar, estable.